TC DE TÓRAX

DESCRIPCIÓN DE HALLAZGOS:
Árbol traqueo-bronquial principal permeable. Múltiples focos de vidrio esmerilado, de predominio periférico y hacia posterior, algunos de ellos condensantes mayor hacia las bases. Enfisema centroacinar y paraseptal, mayor a derecha y hacia los ápices. No se identifican nódulos sospechosos. Superficies pleurales y pericardio sin alteraciones. Corazón de tamaño normal. Ateromatosis coronaria. Grandes vasos mediastínicos de calibre normal. Arterias subclavia derecha aberrante, como variante anatómica. Ateromatosis aórtica y de vasos supraaórticos. No se observan linfonodos mediastínicos aumentados de tamaño. Esqueleto torácico sin lesiones de aspecto agresivo. Pequeña hernia hiatal por deslizamiento.

IMPRESIÓN:
Compromiso parenquimatoso pulmonar bilateral multifocal altamente sugerente de neumopatía COVID 19. Enfisema pulmonar. Ateromatosis aortocoronaria y de vasos supraaórticos. Pequeña hernia hiatal.